TOMOGRAFÍA COMPUTADA DE TÓRAX
HALLAZGOS: Tráquea y bronquios de calibre normal, permeables. Persistencia de la imagen de condensación - atelectasia parcial del lóbulo inferior izquierdo, con parénquima que muestra realce heterogéneo con algunas áreas hipodensas y una pequeña calcificación en su espesor. Engrosamiento septal, de predominio periférico y en lóbulos inferiores, siendo más evidente y de aspecto irregular en base pulmonar derecha. Persiste el moderado derrame pleural izquierdo, con densidad líquida, actualmente de leve de menor cuantía. Asocia leve engrosamiento pleural izquierdo, sin identificar áreas nodulares categóricas. Leve ascenso del hemidiafragma izquierdo. En control actual no se han hecho evidentes numerosos nódulos pulmonares sólidos en el lóbulo inferior derecho, en su mayoría adosados y subpleurales, de hasta 5 mm. En control previo se observaba derrame pleural y atelectasia parcial del lóbulo inferior derecho, que limitaba su visualización. Resolución del derrame pleural derecho. Persisten pequeños nódulos sólidos bilaterales, los de mayor tamaño de hasta 4 mm en segmento ápico posterior del lóbulo inferior izquierdo. Leve incremento de tamaño de algunos nódulos subpleurales y adosados a las cisuras, particularmente en el lóbulo medio y língula, que miden hasta 3 mm. Corazón aumentado tamaño, lateralizado a izquierda, sin cambios. Escasas calcificaciones en arterias coronarias. Arteria pulmonar de calibre normal. Aorta de calibre normal, con numerosas placas ateromatosas mixtas. Arteria subclavia derecha aberrante como variante anatómica, presenta numerosas placas ateromatosas, algunas ulceradas en el segmento retro esofágico, sin variaciones. Los restantes troncos supraaórticos, también muestran placas ateromatosas mixtas, sin cambios Menor tamaño de algunos linfonodos cervicales bajos bilaterales, que miden hasta 6mm. Persisten las adenopatías mediastínicas, algunas parcialmente calcificada; prevasculares, paratraqueales superiores e inferiores bilaterales, subaórticas, subcarinales e hiliares bilaterales de hasta 14mm. También se observa la persistencia de adenopatías pericardio-frénicas bilaterales, periesofágicas y en relación a la cadena torácica interna izquierda de hasta 7mm. No se identifican lesiones infiltrativas óseas evidentes en el esqueleto torácico.
IMPRESIÓN: Numerosos pequeños nódulos pulmonares bilaterales de predominio en lóbulo inferior derecho, en su mayoría subpleurales, pericisurales o adosados, de naturaleza indeterminada. Considerar diseminación linfática de primario conocido. Engrosamiento septal, de predominio en lóbulos inferiores y de aspecto irregular, que puede traducir congestión linfática o linfangitis carcinomatosa. Numerosas adenopatías mediastínicas e hiliares bilaterales, en cadenas mamarias internas y paracardiacas, sin cambios significativos. Persistencia de la imagen de condensación.- atelectasia parcial del lóbulo inferior izquierdo, con realce heterogéneo y asociado a moderado derrame pleural, sin cambios significativos. Ateromatosis aortocoronaria y de vasos supraaórticos. Resto del estudio sin cambios significativos.